Tomografía computada de tórax

Hallazgos:
Árbol tráqueo-bronquial principal permeable. Pulmones bien insuflados, ha desaparecido casi por completo el patrón micronodular descrito en examen previo, y las imágenes de árbol en brote. Persisten algunos nódulos, sin cavitación, en lóbulos superior derecho, y en segmento basal lateral bilateral. Persiste en segmento lateral del lóbulo inferior izquierdo nódulo subpleral, ahora de menor tamaño (8mm). Algunas áreas de retículo y vidrio esmerilado que impresionan de aspecto residual en segmentos anteriores de ambos lóbulos superiores. No se observa derrame pleural. No se observa linfonodos mediastínicos aumentados de tamaño. Grandes vasos mediastínicos de trayecto y calibre normal. Calcificaciones parietales del arco aórtico. Corazón de tamaño normal, sin derrame pleural. Calcificaciones de las a.coronarias.

Impresión:
Desaparición prácticamente completa de los signos de TBC activa. Nódulo pulmonar izquierdo de menor tamaño que en examen previo.